TC de tórax
Hallazgos: Árbol tráqueo-bronquial principal permeable. Atelectasia del lóbulo inferior izquierdo, asociado a derrame pleural ipsilateral de leve mayor cuantía que en examen anterior. Opacidades alveolares en lóbulos superiores de menor extensión. Corazón de tamaño normal. Grandes vasos mediastínicos de trayecto y calibre normales. El tronco de la arteria pulmonar mide 28 mm y la aorta ascendente mide 35 mm. No se observa linfonodos mediastínicos mayores a 10 mm. Catéter venoso yugular derecho con su extremo distal a nivel de la unión entre vena cava superior y aurícula derecha. Sonda enteral llegando con su extremo distal a cavidad gástrica.
Impresión diagnóstica: Pequeños focos de relleno alveolar apicales inespecíficos de menor extensión que en el estudio previo. Derrame pleural izquierdo moderado, de leve mayor cuantía que en estudio previo. Atelectasia parcial del lóbulo inferior izquierdo asociado al derrame.